Tomografía computada de tórax

Hallazgos:
Árbol tráqueo bronquial principal permeable. Bronquiectasias cilíndricas y varicosas en lóbulos superior, medio e inferior derechos. Se asocian a áreas de parénquima de menor atenuación y con escasos elementos vasculares sugerentes de compromiso de la vía aérea periférica (bronquiolitis constrictiva). Atelectasia cicatricial del lóbulo superior derecho y lóbulo medio, el primero de ellos con numerosas calcificaciones parenquimatosas en su espesor. Nódulos parcialmente calcificados en el lóbulo inferior derecho, el mayor de 13 mm de diámetro, sin cambios con respecto a tomografía computada previa del año 2017. Escasas densidades reticulares periféricas de aspecto intersticial en ambos campos pulmonares. Grandes vasos mediastínicos de trayecto y calibre normales. Escasas placas calcificadas en las paredes aórticas. No se observa linfonodos mediastínicos aumentados de tamaño. Corazón de tamaño normal. Pericardio fino.

Impresión diagnóstica:
Bronquiectasias y signos de bronquiolitis constrictiva. Atelectasia cicatricial del lóbulo superior derecho lóbulo medio. Nódulos calcificados de aspecto benigno. Densidades reticulares de aspecto intersticial sin caracteres de especificidad.